TC DE TÓRAX
HALLAZGOS: Árbol tráqueo-bronquial principal permeable. Cambios postquirúrgicos de metastasectomías pulmonares derechas. Ha aparecido un foco de condensación peribroncovascular en el segmento basal posterior del lóbulo inferior izquierdo, sin engrosamiento bronquial ni compromiso asociada de la vía aérea pequeña. Nódulo sólido en el segmento basal lateral del lóbulo inferior izquierdo, de 12 mm, de leve mayor tamaño en estudio previo (11 mm, imagen 217). Los nódulos de los segmentos posterior del lóbulo superior derecho (imagen 94), basal lateral del lóbulo inferior derecho (198), basal anteromedial del lóbulo inferior izquierdo (227) y anterior del lóbulo superior izquierdo (imagen 102) no presentan cambios. Superficies pleurales y pericardio sin alteraciones. No se observa derrame pleural. Grandes vasos mediastínicos de trayecto y calibre normal. Ateromatosis aórtica. Como variante anatómica presenta una arteria subclavia derecha aberrante. Corazón de tamaño normal. No se observa linfonodos mediastínicos aumentados de tamaño. Algunos cambios degenerativos de columna dorsal. Sin lesiones óseas de carácter destructivo. Reservorio de quimioterapia pectoral derecho, con extremo distal del catéter en la vena cava superior. Pequeño nódulo hipodenso tiroideo derecho, sin cambios.
IMPRESIÓN: Aparición de foco de condensación en el lóbulo inferior izquierdo, inespecífico, pudiera ser de origen inflamatorio. Entre los diagnósticos diferenciales considerar neumonía organizada. Se sugiere controlar en 6 a 8 semanas. Leve aumento de tamaño del nódulo pulmonar basal izquierdo y estabilidad de tamaño delos restantes nódulos pulmonares. Resto del estudio sin variaciones significativas.